Informe de TC de tórax
Descripción de hallazgos: Insuflación pulmonar adecuada. Escasas imágenes de enfisema centrolobulillar en ambos pulmones. Nódulo de 4 mm. de diámetro en el segmento lateral del lóbulo medio. El árbol tráqueo bronquial principal se observa permeable. Las estructuras vasculares mediastínicas no presentan alteraciones. No se observa linfonodos mediastínicos aumentados de tamaño . Cámara cardíaca de tamaño normal. No se observa derrame pleural. No se observa derrame pericárdico.
Impresión diagnóstica: Imágenes de enfisema centrolobulillar. No se observa imágenes sugerentes de tuberculosis. Pequeño nódulo de naturaleza indeterminada en el lóbulo medio.